Hallazgos:
Tráquea y bronquios principales permeables. Importante disminución de tamaño de los focos de condensación del lóbulo inferior izquierdo y de la língula, asociados a leve retracción pleural. Resolución casi completa de los pequeños focos de relleno alveolar del lóbulo inferior derecho, persistiendo uno peribroncovacular en el segmento basal lateral. El nódulo paracisural del lóbulo superior derecho (imagen 129) ha disminuido levemente de tamaño, de 8 a 6 mm, los restantes nódulos bilaterales sin cambios significativos. No han aparecido nódulos pulmonares sospechosos. Leve derrame pleural izquierdo. Corazón de tamaño normal. Pericardio fino. Grandes vasos mediastínicos de trayecto y calibre normales. Leve dilatación de una arteria bronquial de la aorta descendente proximal, hacia el hilio izquierdo. Leve disminución de tamaño de las adenopatías mediastínicas, la mayor subcarinal de 16 mm (previo 18). No se identifica lesiones óseas traumáticas ni de aspecto agresivo.

Impresión:
Resolución parcial de los focos de condensación del lóbulo inferior izquierdo y língula y casi completa de los pequeños focos del LID. Leve derrame pleural izquierdo. Leve disminución de tamaño de las adenopatías mediastínicas y del nódulo del lóbulo superior derecho.